TC de tórax

Hallazgos:
El nacimiento de las arterias coronarias es normal. La dominancia es derecha. La medición del calcio coronario es de 211 UA (percentil 85). Árbol traqueo-bronquial principal permeable. Pulmones sin imágenes de condensación ni nódulos sospechosos. Superficies pleurales y pericardio sin alteraciones. Corazón de tamaño normal. Grandes vasos mediastínicos de trayecto y calibre normales. Ateromatosis aórtica, de arterias coronarias y en el plano valvular aórtico. Tronco de la arteria pulmonar de 29 mm. No se observa linfonodos mediastínicos aumentados de tamaño. Esqueleto torácico sin lesiones traumáticas ni infiltrativas evidentes.

Impresión:
Ateromatosis aórtica y de arterias coronarias. Índice de Agatson de 211 UA (alto riesgo).